Informe de TC de tórax
Antecedentes clínicos: TEP.
Hallazgos: Adecuado contraste de la arteria pulmonar y sus ramas principales. Dilatación y defectos de llene centrales en las ramas para el lóbulo medio, para los segmentos anterior y posterior del lóbulo superior derecho, basales anterior, medial y posterior del lóbulo inferior derecho, anterior de lóbulo superior izquierdo y lingulares y en ramas subsegmentarias apicales derechas y de lóbulos superior e inferior izquierdos compatibles con trombos. El tronco arteria pulmonar mide 37 mm. Se observa reflujo del medio de contraste a venas cava inferior y venas suprahepáticas hasta la periferia del hígado. Corazón aumentado de tamaño, con relación VD/ VI menor de 1. Calcificaciones coronarias y stent en coronaria izquierda. Calcificaciones parietales aórticas. No se observa adenopatías mediastínicas. No se identifica derrame pleural. Vía aérea principal permeable. No se observa focos de condensación ni nódulos pulmonares sospechosos. Placas pleurales calcificadas bilaterales. Esqueleto torácico sin lesiones infiltrativas. Secuelas de fracturas costales a derecha. En las venas suprahepáticas, especialmente en la derecha, se observa algunas imágenes hipodensas endoluminales, que pueden corresponder a trombos o a artefacto por flujo, que pueden ser mejor caracterizadas con tomografía computada de abdomen con contraste. Calcificación en el seno renal derecho de 9 mm.
Impresión diagnóstica: Tromboembolismo pulmonar bilateral agudo con algunos signos tomográficos de sobrecarga ventricular derecha. Cardiomegalia. Ateromatosis aortocoronaria. Placas pleurales calcificadas.